TC DE TÓRAX
HALLAZGOS: Vía aérea principal permeable. No se observa imágenes de condensación. Persisten opacidades reticulares periféricas en lóbulos inferiores, de leve mayor cuantía que en examen previo. No se observa panalización. Tres nódulos pulmonares sólidos de 8, 6 y 3 mm. en el lóbulo inferior derecho, sin cambios. Nódulo de 5 mm. en segmento basal antero-medial del lóbulo inferior izquierdo. Opacidad nodular de 2 mm. en segmento anterior de lóbulo superior izquierdo, sin cambios. No se observa derrame pleural ni neumotórax. Grandes vasos mediastínicos de trayecto y calibre normales. Corazón de tamaño normal. Como hallazgo se encontró aneurisma de 15 mm en septo interauricular. No se observa linfonodos mediastínicos mayores de 10 mm. Imágenes focales hipodensas hepáticas, la mayor de ellas en el segmento 8 de 24 mm., de aspecto quístico. Placa y tornillos de osteosíntesis en clavícula izquierda. Fracturas de aspecto antiguo de cuarto y quinto arcos costales anteriores izquierdos. Pequeña hernia diafragmática posterior derecha con contenido adiposo.
IMPRESIÓN DIAGNÓSTICA: Nódulos pulmonares bilaterales de naturaleza indeterminada, sin variaciones respecto a examen previo. Alteración pulmonar intersticial inespecifica, de carácter leve. Aneurisma del septo interauricular.